TC de tórax

Descripción de hallazgos:
Árbol tráqueo-bronquial principal permeable. Dilatación aneurismática de la aorta ascendente de hasta 46mm, con una pequeña placa calcificada en el tercio medio de 5mm. Arco aórtico, aorta descendente y aorta abdominal, en emergencia de tronco celíaco, con placas calcificadas parietales marginales en todo su trayecto, sin dilatación. Grandes vasos supra-aórticos de trayecto y calibre normal, con algunas placas calcificadas en el tronco arterial braquiocefálico y origen de la arteria subclavia izquierda. Pulmones bien insuflados, sin imágenes de condensación. Nódulo sólido en el segmento anterior del lóbulo superior derecho de 5mm (imagen 28), otros 3 nódulos menores a 3mm en el mismo segmento. Nódulo poligonal cisural derecho de 6mm (imagen 49), que impresiona corresponder a linfonodo. Nódulos menores de 3mm en segmento ápico-posterior del lóbulo superior izquierdo, asociado a micronódulos peribronquiolares. No se observa derrame pleural ni neumotórax. No se observa linfonodos mediastínicos aumentados de tamaño. Corazón con crecimiento de las cavidades izquierdas. Esclerosis cálcica de velos de la válvula aórtica y del anillo valvular mitral. Calcificaciones de coronarias derecha, descendente anterior y circunfleja. No se observa derrame pericárdico. Estudio en ventana ósea no muestra lesiones infiltrativas.

Impresión:
Dilatación aneurismática de aorta ascendente. Ateromatosis aórtica según lo descrito. Ateromatosis coronaria. Esclerosis cálcica de la válvula aórtica y de anillo valvular mitral. Pequeños nódulos pulmonares inespecíficos.